Hallazgos:
Tráquea y árbol bronquial izquierdo permeable. La masa pulmonar basal derecha y el conglomerado de adenopatías hiliares, previamente descritos, actualmente disminuyen de calibre el bronquio fuente derecho y su división para el lóbulo superior, y ocluyen casi totalmente los bronquios para el lóbulo inferior y medio, determinando atelectasias completas del LID y LM. Los segmentos ventilados del LSD, muestran nódulos y masas de hasta 4 cm de eje mayor, y engrosamiento nodular septal y de las paredes bronquiales. El pulmón izquierdo, presenta numerosos nódulos sólidos, algunos de ellos cavitados, de distribución al azar, de hasta 8 mm en el segmento basal lateral, de mayor tamaño y número que en examen previo. Opacidades reticulares y en vidrio esmerilado, de predominio periférico, mayores en los lóbulos superiores, asociadas a bronquiolectasias por tracción, sin cambios. Severo derrame pleural derecho. Corazón de tamaño conservado. No se observa derrame pericárdico. Grandes vasos mediastínicos sin cambios. Múltiples adenopatías mediastínicas de hasta 14 mm, y linfonodos paracardiacos derechos aumentados en número. También se identifican adenopatías supraclaviculares a derecha. No se observan lesiones óseas destructivas.

Impresión diagnóstica:
Control de masa pulmonar derecha, con compromiso casi total del pulmón derecho según lo descrito y severo derrame pleural ipsilateral. Nódulos pulmonares de mayor número y tamaño, compatibles con implantes secundarios. Adenopatías mediastínicas y supraclaviculares derechas. Signos de enfermedad pulmonar difusa con fibrosis, sin cambios.